Descripción de hallazgos: Vía aérea central permeable. Estructuras vasculares mediastínicas de trayecto y calibre normales. Placas calcificadas en las paredes aórticas. No se observan linfonodos mediastínicos aumentados de tamaño. No se observan nódulos pulmonares sospechosos. Finas bandas atelectásicas en las bases pulmonares. Corazón de tamaño normal. Calcificaciones en territorio de arterias coronarias. Calcificaciones en el plano de la válvula aórtica.
Impresión: Sin evidencia de diseminación intratorácica de su enfermedad de base. Ateromatosis aórtica y coronaria. Calcificaciones en el plano de la válvula aórtica.